INFORME DE TC DE TÓRAX
HALLAZGOS: Árbol tráqueo-bronquial principal permeable. Pulmones adecuadamente insuflados. Estabilidad del tamaño de la opacidad nodular en vidrio esmerilado en el segmento apical del lóbulo superior derecho (imagen 70) y del nódulo sólido subpleural en el segmento inferior de la língula (imagen 232). Ya no es evidente el nódulo paracisural lingular. No han aparecido otros nódulos sospechosos. No se identifican imágenes de condensación. Superficies pleurales y pericardio sin alteraciones. Grandes vasos mediastínicos de trayecto y calibre normal. Corazón de tamaño normal. La adenopatía paracardíaca derecha y el linfonodo en la cadena mamaria interna derecha no presentan cambios significativos. No se identifica otros linfonodos mediastínicos ni hiliares aumentados de tamaño. Esqueleto torácico sin lesiones agresivas evidentes. Reservorio de quimioterapia en región pectoral derecha, con extremo distal del catéter en la vena cava superior.
IMPRESIÓN: Estabilidad en los nódulos pulmonares descritos así como en la adenopatía paracardíaca derecha. No han aparecido nódulos sospechosos.